Informe de TC de tórax

Hallazgos:
Aorta y arteria pulmonar permeables, de calibre normal. Calcificaciones parietales en el arco aórtico. No se observan adenopatías mediastínicas. Corazón de tamaño normal. No se observa derrame pericárdico. Tráquea y bronquios principales permeables. Tubo endotraqueal bien posicionado. Drenajes pleurales tipo pigtail bilateral, con desaparición del derrame a izquierda y resolución parcial a derecha. Persiste la completa atelectasia del lobulo inferior derecho. A izquierda se observa reexpansión del lobulo inferior, con bandas atelectásicas subsegmentarias basal y língular. No se observan imágenes sugerentes de émbolos sépticos.